Tomografía computada de tórax
Hallazgos: Los pequeños nódulos pulmonares visualizados en estudio anterior permanecen sin cambios excepto uno ubicado en el lóbulo superior derecho que medía no más de 2 mm. y actualmente mide 4 mm. Actualmente también se observa un nódulo muy pequeño de 2 mm. en el segmento posterior del lóbulo inferior izquierdo que no era visible en estudio previo. Bandas lineales de aspecto residual en el pulmón derecho. No se observan focos de condensación ni derrame pleural. Bronquios principales normales. Traquea de morfología y tamaño conservado. No se observa imágenes de recidiva local ni adenopatías en los segmentos traqueales visibles en este estudio. No se observan adenopatías cervicales, axilares ni en el mediastino. Corazón de tamaño normal.
Impresión: Pequeños nódulos pulmonares bilaterales, con leve aumento de tamaño de uno de ellos ubicado en el lóbulo superior derecho y aparición de otro muy pequeño en el lóbulo inferior izquierdo al comparar con examen del año 2007. Se sugiere controlar.